Hallazgos:
Vía aérea principal permeable. No se observan imágenes de condensación. Algunos nódulos pulmonares bilaterales de hasta 4 mm. No se observa derrame pleural ni neumotórax. Grandes vasos mediastínicos de calibre conservado, con algunas placas de ateroma parietales aórticas parcialmente calcificadas. Corazón de tamaño normal. Calcificaciones en arterias coronarias. Linfonodos mediastínicos de tamaño normal. Reservorio con catéter con extremo insinuado en vena cava superior. Gran hernia hiatal por deslizamiento, que contiene el fondo gástrico y se asocia a dilatación del esófago hacia proximal, con contenido líquido- gaseoso. Pequeñas hernias diafragmáticas posteriores, con contenido adiposo.

Impresión diagnóstica:
Pequeños nódulos pulmonares bilaterales de naturaleza indeterminada. Gran hernia hiatal por deslizamiento con fondo gástrico en el tórax. Ateromatosis cálcica aórtica y de arterias coronarias.